INFORME DE TC DE TÓRAX
ANTECEDENTES CLÍNICOS: Shock séptico, neumonía aspirativa, control.
HALLAZGOS: Vía aérea principal permeable, con algunas secreciones en el lumen del bronquio fuente derecho. Tubo traqueal en posición alta, a 83 mm de la carina. Atelectasia y condensación del LII. Persiste extenso compromiso alveolar multifocal bilateral, caracterizado por focos de relleno alveolar de distribución en parche y opacidades parenquimatosas con patrón "en empedrado". Derrame pleural bilateral moderado, a izquierda con contenido de mayor densidad en posición declive, posiblemente hemático. No se observa neumotórax. Grandes vasos mediastínicos permeables de calibre conservado. Calcificaciones parietales aórticas. Aumento de tamaño de las aurículas.No se observa derrame pericárdico. Catéter central derecho con extremo distal en vena cava superior. Linfonodos mediastínicos de hasta 11 mm en la región paratraqueal inferior derecha. Sonda enteral avanzada a abdomen. Esqueleto torácico sin lesiones destructivas. Leve aumento de densidad de las partes blandas cervicales inferiores derechas en relación a sitio de ingreso de catéter central.
IMPRESIÓN DIAGNÓSTICA: Extenso compromiso alveolar multifocal bilateral. Derrame pleural bilateral moderado. Tubo traqueal en posición alta.